TC de tórax
Hallazgos: Árbol traqueo-bronquial principal permeable. Los pulmones muestran extenso compromiso nodular centrolobulillar, la mayoría con morfología en “árbol en brote”, mayor en lóbulos superiores, algunos confluentes, asociados a dos condensaciones, la mayor en segmento anterior del LSD y otra en LM. Algunas opacidades peribroncovasculares en vidrio esmerilado en el lóbulo inferior derecho. Superficies pleurales y pericardio sin alteraciones. Corazón de tamaño normal. Grandes vasos mediastínicos de trayecto y calibre normales. No se observan linfonodos mediastínicos aumentados de tamaño. Esqueleto torácico sin lesiones traumáticas ni infiltrativas evidentes. Sonda enteral en esófago avanzada a abdomen. Catéter venoso yugular derecho con extremo distal en vena cava superior.
Impresión: Hallazgos compatibles con neumonia multifocal y bronquiolitis infecciosa, altamente sugerente de infección por TBC con diseminación endobronquial.